Hallazgos: Aorta torácica permeable. En la pared inferolateral izquierda del arco aórtico se identifica una placa ateromatosa hipodensa, parcialmente calcificada en la periferia, con una úlcera penetrante de 7 mm de profundidad al que determina leve dilatación del vaso este nivel, sin hematomas asociados ni cambios inflamatorios del tejido adiposo perivascular. No se observa flap de disección aórtica. También se observa placas de ateroma parcialmente calcificadas en aorta descendente, algunas de superficie irregular. Medidas aórticas: Anillo valvular aórtico: 23 x 24 mm Porción sinusal: 33 x 34 x 35 mm. Unión sino-tubular: 28 x 29 Aorta ascendente proximal: 32 x 34 mm Aorta ascendente distal: 32 x 32 mm Arco aórtico: 27 x 25 mm Istmo: 33 x 34 Aorta descendente: 25 x 25 mm. Tronco de la arteria pulmonar mide 27 mm de diámetro. Troncos supraaórticos permeables, elongados, de calibre normal. Como variante anatómica, la arteria vertebral izquierda tiene un origen común con la arteria subclavia izquierda en el arco aórtico. Corazón de tamaño normal. Linfonodo mediastínico del grupo 3A aumentado de tamaño, mide 12 mm en su eje corto. No identifico otros linfonodos mediastínicos ni hiliares mayores 10 mm. No se observa derrame pleural ni pericárdico. Árbol traqueobronquial principal permeable. No se observa imágenes de condensación. Nódulo pulmonar sólido en segmento apical del lóbulo superior derecho, que mide 4 mm (imagen 48) y un otro nódulo cisural izquierdo de 3 mm (imagen 172). No se observa nódulos de morfología sospechosa. Leve enfisema pulmonar paraseptal. Esqueleto torácico sin lesiones traumáticas ni infiltrativas. Cambio degenerativo de la columna dorsal. Hernia hiatal por deslizamiento.
Impresión: Enfermedad ateromatosa de la aorta torácica, con úlcera penetrante en el arco aórtico, sin signos de complicación actual. Adenopatía mediastínica, inespecífica. Hernia hiatal por deslizamiento. Leve enfisema pulmonar.